Informe de TC de tórax

Hallazgos:
Árbol traqueobronquial principal permeable. Leve a moderado engrosamiento traqueobronquial. Extensas opacidades en vidrio esmerilado y reticulares que comprometen todos los lóbulos con distribución basal y subpleural más acentuado en pulmón derecho asociado a bronquiectasias, y escasas bronquielectasias, por tracción en sus lóbulos medio e inferior. Con algunos pequeños focos de consolidación periférica en el segmento posterior y en la unión de los segmento apical y anterior del LSD. No se observan nódulos sospechosos evidentes. Superficies pleurales y pericardio sin alteraciones. Corazón de tamaño normal. Placa calcificada en arteria coronaria izquierda. Grandes vasos mediastínicos de trayecto y calibre conservados. Algunas placas calcificadas en arco aórtico. Linfonodos mediastínicos menores a 10 mm, algunos parcialmente calcificados. Esqueleto torácico sin lesiones de aspecto agresivo.

Impresión:
Opacidades pulmonares extensas bilaterales, con predominio de vidrio esmerilado y componente de organización, escasos elementos de fibrosis, el patrón es típico de covid 19. Leve ateromatosis cálcica aortocoronaria.